Hallazgos:
Tráquea, vía aérea central permeables. No observo focos de condensación ni aumento de la densidad en vidrio esmerilado. Opacidad lineal basal derecha de aspecto atelectásico. Corazón y grandes vasos del mediastino de calibre y trayecto normal. No se demostró adenopatias axilares, mediastinicas ni supraclaviculares.

Impresión:
Sin hallazgos de significado patológico.